TC de tórax

Hallazgos:
No se observan defectos de llene en el árbol arterial pulmonar compatibles con trombos. Tronco de la arteria pulmonar de 22 mm de diámetro. Leve prominencia de cámaras cardiacas derechas. Grandes vasos mediastínicos sin alteraciones. Aorta toráxica de calibre normal, no se observan imágenes sugerentes de disección, hematoma intramural ni úlcera perforante. No se observan linfonodos mediastínicos aumentados de tamaño. Superficies pleurales y pericardio sin alteraciones. Árbol traqueo-bronquial principal permeable. Pulmones adecuadamente insuflados, sin imágenes de condensación ni nódulos.

Impresión diagnóstica:
Examen sin evidencias de tromboembolismo pulmonar ni disección aórtica. Leve prominencia de cavidades cardiacas derechas